TOMOGRAFÍA COMPUTADA DE TÓRAX

HALLAZGOS:
La aorta torácica presenta un calibre normal en todos sus segmentos. Se observan algunas placas de ateroma en su porción descendente. No se identifica flap de disección, hematomas ni estenosis significativa. Las medidas aproximadas de la raíz y de la aorta torácica son: - Anillo aórtico 30 x 22 mm - Porción sinusal 33 x 33 x 31 mm - Unión sinotubular 27 x 28 mm - Aorta ascendente tubular 33 x 33 mm - Arco proximal 29 x 29 mm - Arco distal 28 x 28 mm - Istmo 24 x 24 mm - Aorta a nivel del diafragma de 21 x 21 mm. Troncos supraaórticos de configuración habitual, sin lesiones. Tronco de la arteria pulmonar de 22 mm de diámetro. Ramas principales e intrapulmonares permeables, no hay evidencia de tromboembolismo. Corazón de tamaño normal. Diámetro ventriculo izquierdo: 45 mm Diámetro del septo interventricular: 9 mm Diámetro pared lateral de ventrículo izquierdo: 8 mm Diámetro del ventrículo derecho: 45 mm Pericardio sin alteraciones. Placas de ateroma calcificadas en arterias coronarias descendente anterior y su primera diagonal, circunfleja y coronaria derecha, con flujo hacia distal. Stent en la arteria descendente anterior, con flujo hacia distal. No se observa linfonodos mediastínicos mayores de 10 mm. Superficies pleurales y pericardio sin alteraciones. Árbol traqueo-bronquial principal permeable. Traqueocele posterolateral derecho. Pulmones sin imágenes de condensación. Nódulo pulmonar sólido de 5 mm en el segmento apicoposterior del lóbulo superior izquierdo. (Imagen 32). Esqueleto torácico sin lesiones traumáticas ni destructivas evidentes. Espondilosis dorsal multisegmentaria, formación de puentes óseos.

IMPRESIÓN DIAGNÓSTICA:
Angiotac de tórax sin evidencia de síndrome aórtico agudo ni tromboembolismo pulmonar. Ateromatosis calcificada coronaria. Nódulo pulmonar izquierdo, inespecífico.